Tomografía computada de tórax

Hallazgos:
Árbol traqueo-bronquial principal permeable. No se observa imágenes de condensación. Persisten los nódulos poligonales del LID (imagen 216 y 230) y en el LII (imagen 207), sin cambios. No han aparecido otros nódulos. Superficies pleurales y pericardio sin alteraciones. Corazón de tamaño normal. Grandes vasos mediastínicos de trayecto y calibre normales. Ateromatosis aórtica y coronaria. No se observan linfonodos mediastínicos aumentados de tamaño. Esqueleto torácico sin lesiones.

Impresión:
Nódulos pulmonares bilaterales de naturaleza indeterminada, sin cambios respecto a estudio previo. Ateromatosis aortocoronaria.